Descripción de hallazgos:
Árbol traqueo-bronquial principal permeable. No se observan imágenes de condensación. Numerosos nódulos sólidos de distribución aleatoria en ambos campos pulmonares, homogéneos, el de mayor tamaño es un nódulo alargado que mide 22 mm de diámetro mayor ubicado en el segmento basal anteromedial del lóbulo inferior izquierdo (imagen 188). Bandas atelectásicas de segmento medias de lóbulo medio y segmento basal anteromedial del lóbulo inferior izquierdo. Superficies pleurales y pericardio sin alteraciones. Corazón de tamaño normal. Grandes vasos mediastínicos de trayecto y calibre normales. Placas de ateroma calcificadas parietales en arco aórtico y aorta descendente. No se observan linfonodos mediastínicos aumentados de tamaño. Masa subglótica sin cambios. Espondilosis dorsal. No se observan lesiones óseas infiltrativas. Pequeña hernia hiatal por deslizamiento.

Impresión diagnóstica:
Nódulos pulmonares bilaterales, compatible con implantes. Ateromatosis cálcica aórtica.